Informe de TC de tórax
Hallazgos: Vía aérea principal permeable. No se observan imágenes de condensación. Nódulo subsólido de 5 mm en el LSI (imagen 93). Pequeño granuloma calcificado de 2 mm en el segmento basal lateral del lóbulo inferior derecho. Sin evidencia de derrame pleural. Grandes vasos mediastínicos de calibre normal. Ateromatosis cálcica de arteria DA y circunfleja. Corazón de tamaño normal, sin derrame pericárdico. No se identifica linfonodos mediastínicos aumentado tamaño. Sin lesiones óseas de aspecto agresivo. Colecistolitiasis Hígado con densidad disminuida en forma difusa, con prominencia del lóbulo caudado y aumento del plano intercisural. Hallazgos: Nódulo subsolido de naturaleza indeterminada en el LSI. Ateromatosis cálcica de arterias coronarias. Colecistolitiasis. Signos de esteatosis hepática y probable daño hepático .